HALLAZGOS:
Tráquea y bronquios permeables. Artefactos de movimiento en las regiones basales. No se observan focos de condensación. Banda atelectásica subsegmentaria en el lóbulo inferior derecho. No se observan nódulos pulmonares sospechosos. Superficies pleurales normales, sin derrame. Aorta torácica y arteria pulmonar de calibre conservado. Placas de ateroma en la pared aórtica. Corazón de tamaño límite normal superior. No se observan adenopatías mediastínicas o hiliares. Linfonodos cervicales inferiores y axilares normales. Estructura ósea sin lesiones destructivas o infiltrativas. Mastectomía izquierda.

IMPRESIÓN DIAGNÓSTICA:
Examen sin hallazgos sugerentes de enfermedad neoplásica en el tórax. Mastectomía izquierda. Aterosclerosis aórtica.